ANTECEDENTES CLÍNICOS: Etapificación cáncer gástrico.
HALLAZGOS: Tráquea y bronquios principales permeables. Engrosamiento bronquial difuso y bronquiectasias en lóbulos inferiores , lóbulo medio y lóbulo superior derecho. No se identifican imágenes de condensación. Patrón de atenuación en mosaico parcheado bilateral, que se acentúa con adquisición en espiración. Nódulo pulmonar sólido de 6 mm en segmento apicoposterior del lóbulo superior izquierdo con pequeña calcificación puntiforme central y numerosos nódulos pulmonares calcificados derechos, benignos. Nódulo pulmonar sólido de 5 mm en segmento superior del lóbulo inferior derecho (imagen 160). Pericardio sin alteraciones. Gruesa calcificación pleural anterolateral derecha y bandas parenquimatosas en campo pulmonar derecho de aspecto cicatricial. Calcificación puntiforme adyacente al hemidiafragma derecho. No se observa derrame pleural Grandes vasos mediastínicos de calibre conservado. Placas ateromatosas en arco aórtico y en arteria subclavia izquierda, con escasas calcificaciones. Corazón de tamaño normal. Calcificaciones en vasos coronarios y en plano valvular aórtico. No se observan linfonodos mediastínicos aumentado de tamaño. Linfonodos paratraqueales e hiliares derechos calcificados. Esqueleto torácico sin lesiones de aspecto infiltrativo evidentes. Cambios degenerativos en columna multisegmentarios. Glándula tiroides aumentada de tamaño, con nódulos bilaterales, el de mayor tamaño a izquierda de 26 mm, con calcificaciones en su espesor.
IMPRESIÓN DIAGNÓSTICA: Nódulo pulmonar derecho de naturaleza indeterminada. Bronquiectasias y signos de enfermedad de la vía aérea pequeña. Placa calcificada pleural derecha, de aspecto cicatricial. Considerar antecedente de exposición al asbesto. Ateromatosis aortocoronaria y de vasos supraaórticos. Bocio multinodular, con nódulo tiroideo izquierdo que se sugiere caracterizar con ecografía.